Tomografía computada de tórax
Descripción de hallazgos: Árbol tráqueo-bronquial principal permeable. Grandes vasos mediastínicos de trayecto y calibre normal. Circulación colateral en pared torácica izquierda. No se identifican evidentes imágenes de trombosis venosa. Pulmones bien insuflados, sin imágenes de condensación. En este control se observa pequeño nódulo en el segmento apicoposterior del LSI de 3 mm, no presente en examen previo. No se observa derrame pleural. No se observa linfonodos mediastínicos aumentados de tamaño. Corazón de tamaño normal.
Impresión: Pequeño nódulo en segmento apicoposterior del LSI, de naturaleza indeterminada que no se observaba en estudios previos.